TC de tórax
Descripción de hallazgos: Árbol tráqueo-bronquial principal permeable. Grandes vasos mediastínicos de trayecto y calibre normal. Pulmones bien insuflados, sin imágenes de condensación ni nódulos. No se observa derrame pleural. Corazón de tamaño normal.
Impresión: Tu rectal en estudio. Examen sin evidencias de diseminación en tórax.